HALLAZGOS:
Se obtiene buena opacificación de la arteria pulmonar y sus ramas. No se observan defectos de llene en el árbol arterial pulmonar compatibles con trombos. Tronco de la arteria pulmonar de 27 mm de diámetro. Cambios postquirúrgicos en pulmón derecho, con signos de segmentectomía. Extensa masa neoplásica multilobulada con algunas áreas centrales hipodensas sugerentes de necrosis y realce periférico, que ocupa gran parte de la cavidad pleural derecha e infiltra el parénquima pulmonar, desplazando el mediastino hacia contralateral. Esta lesión se extiende hacia el retroperitoneo y destruye parte de la pared del tórax extendiéndose también hacía la región supraclavicular y partes blandas de la pared torácica derecha, con osteólisis del sexto arco costal. Determina atelectasia e infiltración de casi todo el campo pulmonar derecho, persistiendo sólo parcialmente insuflada la región apical y basal posterior del pulmón derecho. Invade el mediastino determinando compresión de ambas aurículas, de la vena cava superior y de la arteria pulmonar derecha y sus ramas, algunas de las cuales parece amputarlas al igual que las venas pulmonares superior e inferior derechas. Infiltra y disminuye de calibre el bronquio fuente derecho así como sus ramas. Engrosamiento de los septos del pulmón derecho que se observa insuflado. Múltiples implantes pleurales derechos, de similares características. Adenopatías mediastínicas, hiliares y paratraqueales inferiores bilaterales. Adenopatías supraclaviculares derechas. Derrame pleural izquierdo y pericárdico leves. Traqueal y bronquio fuente izquierdo permeables. Campo pulmonar izquierdo insuflado, con atelectasia del segmento basal posterior, no identificando nódulos pulmonares mayores de 4 mm.

IMPRESIÓN DIAGNÓSTICA:
Examen sin evidencias de tromboembolismo pulmonar. Gran masa de aspecto neoplásico conocida que ocupa casi la totalidad del espacio pleural derecho, con signos de invasión y destrucción de la pared torácica, extendiéndose hacia las regiones supraclavicular, partes blandas de la pared torácica y retroperitoneo. Extenso compromiso de broncovascular, principalmente del hilio pulmonar derecho y de estructuras mediastínicas, implantes pleurales y múltiples adenopatías en mediastino y supraclaviculares, de aspecto secundario. Leve derrame pleural izquierdo y pericárdico.